TOMOGRAFÍA COMPUTADA DE TÓRAX
ANTECEDENTES: Neoplasia mama metastásico. Se dispone de informe de PET/CT de agosto de 2019.
DESCRIPCIÓN DE HALLAZGOS: Tráquea y bronquios permeables. Parénquima: Los nódulos y masas pulmonares han aumentado de tamaño p.ej. la masa en relación a suturas pulmonares superiores del lóbulo superior izquierdo que medía 53 x 26, mide 57 x 37 mm y en el lóbulo superior derecho que medía 33 x 26 mm, mide 35 x 28 mm. Una lesión del segmento posterior del lóbulo superior derecho que medía 20 mm mide 27 mm. Pleura normal. Aorta torácica y arteria pulmonar de calibre conservado. Vía venosa en tronco venoso braquiocefálico derecho. Corazón de tamaño normal. Adenopatías mediastínicas, la mayor de ellas paratraqueal derecha de 23 mm el eje mayor. Estructura ósea sin lesiones. Pared torácica sin hallazgos.
IMPRESIÓN DIAGNÓSTICA: Masas y nódulos pulmonares bilaterales de mayor tamaño según informe estudio previo. Adenopatías mediastínicas sin variaciones.